Antecedentes:
Obs neumonía.

Hallazgos:
Tráquea y bronquios permeables. Engrosamiento bronquial bilateral. Banda atelectásicas subsegmentarias basales bilaterales. No se observan focos de condensación ni nódulos mayores de 5 mm. Superficies pleurales sin engrosamientos o derrame. Aorta torácica y arteria pulmonar de calibre conservado. Placas de ateroma escasas en la pared aórtica. Corazón con aumento de tamaño del VI. No se observan adenopatías hiliares o mediastínicas. Linfonodos cervicales inferiores y axilares normales. A leve acuñamiento por parte del plano de T12.

Impresión:
Signos inflamatorios bronquiales. Bandas atelectásicas basales bilaterales. Cardiomegalia.